Tomografía computada de tórax
Descripción de hallazgos: Árbol tráqueo-bronquial principal permeable. Campos pulmonares sin imágenes de condensación ni nódulos sospechosos. Enfisema centrolobuilillar de predominio en lóbulos superiores. Atelectasias subsegmentarias basal izquierda y en lóbulo medio. Múltiples adenopatías cervicales inferiores y mediastínicas, a nivel paratraqueal inferior derecho, paraaroticas, subcarinales e hiliares bilaterales de hasta 20 mm, algunas de las cuales presentan centro hipodenso. Grandes vasos mediastínicos de trayecto y calibre normal. Ateromatosis cálcica del arco aortico. No se observa derrame pleural ni pericardico. Corazón de tamaño normal. Nódulo tiroideo derecho de 20mm. Espondilosis dorsal. No se identifican lesiones óseas destructivas.
Impresión: Adenopatías cervicales inferiores, mediastínicas e hiliares bilaterales. Enfisema pulmonar. Nódulo tiroideo derecho. Ateromatosis cálcica aórtica.